Informe de TC de tórax
Hallazgos: Árbol tráqueo-bronquial principal permeable. Grandes vasos mediastínicos de trayecto y calibre normal. Placas ateromatosas calcificadas en arco aortico y aorta descendente torácica. Nódulo de 4mm en el segmento posterior del lobulo superior derecho. Áreas de reticulado intralobulillar, vidrio esmerilado, bronquiectasias y bronquiolectasias por tracción, de predominio periférico, en ambos pulmones. Escasa panalización. No se observa derrame pleural. No se observa linfonodos mediastínicos aumentados de tamaño. Corazón de tamaño normal. Espondilosis dorsal multisegmentaria. Aumento de tamaño del lobulo tiroideo izquierdo, con tercio inferior en mediastino anterior. Imagen sacular de 11mm con contenido aéreo, en contacto con la pared posterior del esófago superior.
Impresión: Enfermedad pulmonar intersticial difusa con elementos de fibrosis. Por la ausencia de panal como elemento predominante, puede corresponder tanto a UIP como NSIP fibrosa. Nódulo pulmonar de aspecto indeterminado. Bocio endotorácico. Divertículo de Zenker.